Informe de TC de tórax

Hallazgos:
Árbol traqueo-bronquial principal permeable. Pulmones adecuadamente insuflados, sin imágenes de condensación ni nódulos sospechosos. Superficies pleurales y pericardio sin alteraciones. Corazón de tamaño normal. Grandes vasos mediastínicos de trayecto y calibre normales. No se observa linfonodos mediastínicos aumentados de tamaño. Esqueleto torácico sin lesiones traumáticas ni destructivas evidentes. Reservorio de quimioterapia en región pectoral derecha, con extremo distal en vena cava superior. Marcador de biopsia esterotáxica de la región mamaria izquierda.

Impresión:
Examen sin hallazgos de diseminación torácica de patología de base.